TC DE TÓRAX
HALLAZGOS: Aneurisma aórtico no trombosado desde la unión sinotubular extendiéndose hacia la aorta ascendente y arco, recuperando el calibre a nivel del istmo. Hacia distal, gran aneurisma de la aorta descendente, con flujo enlentecido que se llena progresivamente en fases tardías, presenta trombo excéntrico parcialmente calcificado. No se observa vasos intramurales a flap de disección ni hematoma parietal asociado, tampoco cambios del tejido adiposo periaórtico. Placas de ateroma no calcificadas ulceradas en el origen de arteria subclavia izquierda. Medidas de la aorta: Segmento Medida (mm) Anillo valvular aórtico 20 X 24 Porción sinusal 29 X 29 X 28 Unión sino-tubular 34 Aorta ascendente proximal 61 Aorta ascendente distal 56 Arco aórtico 46 Istmo 36 Aorta descendente (máx, nivel VPII) 77 x 72 Aorta infradiafragmática 37 Válvula aórtica tricúspide. Tronco de la arteria pulmonar de 27 mm de diámetro. Cardiomegalia con dilatación de las cavidades derechas y de la aurícula izquierda. Calcificación de las arterias coronarias. Leve derrame pleural bilateral, mayor a izquierda, con densidad de agua y atelectasia casi completa del lóbulo inferior izquierdo. Árbol traqueobronquial principal permeable. Engrosamiento de las paredes bronquiales en forma difusa. No se observa focos de condensación. Enfisema paraseptal substancial, de predominio en lóbulos superiores. Moderado enfisema centroacinar. Nódulo sólido de 17 x 13 mm en el segmento ápico posterior del lóbulo superior izquierdo (serie 4, imagen 56) asociado a bandas atelectásicas adyacentes. Se identifica otros nódulos más pequeños en lóbulos superiores de morfología estrellada parcialmente calcificados asociados a bandas atelectásicas, que impresionan de aspecto fibrocicatricial. Nódulos pulmonares calcificados bilaterales de hasta 9 mm, benignos. No se observan adenopatías mediastínicas, hiliares ni axilares. Desplazamiento hacia anterior y lateral izquierdo del esófago y del bronquio fuente izquierdo por el aneurisma anteriormente descrito. Tiroides de tamaño conservado con nódulo predominantemente hipodenso en el lóbulo derecho que mide 13 mm. Aumento de la cifosis dorsal, con cambios degenerativos multisegmentarios. Cuerpo óseo corticado de 10 mm en el canal medular a la altura del cuerpo vertebral T9.
IMPRESIÓN: Gran aneurisma parcialmente trombosado de la aorta descendente, por tamaño con alto riesgo de rotura. Aneurisma de raíz aórtica y aorta ascendente. Derrame pleural bilateral leve. Cardiomegalia con dilatación de cavidades derechas y aurícula izquierda. Ateromatosis aortocoronaria y de vasos supraaórticos. Nódulo pulmonar sólido en el lóbulo superior izquierdo, que se sugiere controlar. Enfisema pulmonar. Nódulo tiroideo derecho.